TC de tórax
Hallazgos: Masa cervical paralaringea izquierda de densidad heterogenea de 9cm por 6cm. Nódulos tiroideos hipodensos bilaterales. Árbol tráqueo-bronquial principal permeable. Grandes vasos mediastínicos de trayecto y calibre normal. Aorta con calcificaciones parietales. Pulmones parcialmente insuflados. Enfisema centrolobulillar y paraseptal de predominio en los lóbulos superiores. Nódulos de 8 mm y de 1,5mm (calcificado) en el segmento anterior del LSD. Nódulo pequeño calcificado en el segmento lateral del LII No se observa derrame pleural. No se observan linfonodos mediastínicos aumentados de tamaño. Corazón de tamaño normal. Cambios degenerativos en la columna dorsal. Imágenes hiperdensas en el fondo vesicular que pueden corresponder a colelitiasis.
Impresión: Masa cervical paralaringea izquierda. Nódulo pulmonar en LSD de aspecto indeterminado. Enfisema centrolobulillar y paraseptal de predominio en lóbulos superiores. Signos sugerentes de colelitiasis, se sugiere complementar con ECO Abdominal.